Informe de TC de tórax
Descripción de hallazgos: Árbol traqueo-bronquial principal permeable. No se observa focos de condensación ni nódulos sospechosos. No se observa derrame pleural. Grandes vasos mediastínicos de trayecto y calibre normal. Corazón de tamaño normal. Pericardio sin alteraciones. Linfonodos mediastínicos normales. Persiste linfonodo hiliar derecho de 10 mm, sin cambios (imagen 151). Nódulo hipodenso tiroideo izquierdo de 8 mm, sin cambios significativos. Esqueleto torácico sin lesiones destructivas.
Impresión: Examen sin evidencia de diseminación intratorácica de su primario conocido.